TOMOGRAFÍA COMPUTADA DE TÓRAX

HALLAZGOS:
Tráquea y bronquios principales permeables, de calibre habitual. Los nódulos pulmonares descritos en tomografía previa no han aumentado de tamaño- No se han agregado nuevos nódulos pulmonares. Corazón de forma y tamaño normales, sin derrame pericárdico. Aorta torácica y vasos supraaórticos permeables de calibre habituales. Linfonodos mediastínicos menores de 10 mm.

IMPRESIÓN:
Control de cáncer vesical operado, con nódulos pulmonares sin cambios significativos respecto a control anterior.